Informe de TC de tórax

Hallazgos:
Árbol traqueo-bronquial principal permeable. Atelectasias bibasales subsegmentarias. Condensación del segmento posterior del lóbulo superior derecho y opacidades en vidrio esmerilado del segmento anterior del mismo lóbulo. No se identifican otras imágenes de condensación ni nódulos. Leve engrosamiento de las paredes bronquiales asociado a escasos fenómenos de impactación mucosa en la vía aérea periférica en lóbulos inferiores. Engrosamiento pleural focal a nivel de 8vo arco costal posterior derecho. Resto de superficies pleurales y pericardio sin alteraciones. Corazón de tamaño normal. Grandes vasos mediastínicos de trayecto y calibre normales. Placas de ateroma calcificado en el arco aórtico y aorta descendente. No se observan linfonodos mediastínicos aumentados de tamaño. Fractura antigua del quinto arco costal anterior derecho. Resto del esqueleto torácico sin lesiones traumáticas ni infiltrativas evidentes.

Impresión:
Condensación del segmento posterior y opacidades en vidrio esmerilado del segmento anterior del LSD, sugerentes de cuadro inflamatorio-infeccioso. Escasos fenómenos de impactación mucosa de la vía aérea pequeña asociado a leve engrosamiento de paredes bronquiales. Engrosamiento pleural focal derecho. Ateromatosis aortica.